TOMOGRAFÍA COMPUTADA DE TÓRAX

HALLAZGOS:
Árbol traqueo-bronquial principal permeable. Escasas bronquiectasias y cambios cicatriciales a nivel del segmento anterior del LSI y la língula. Leve disminución de volumen del LII. No se observan imágenes de condensación ni nódulos mayores a 4 mm. Superficies pleurales y pericardio sin alteraciones. Corazón de tamaño normal. Placas ateromatosas calcificadas a nivel de vasos coronarios, cayado aórtico, vasos supraaórticos, Aorta descendente y Aorta abdominal y sus ramas viscerales en sus segmentos evaluables. Grandes vasos mediastínicos de trayecto y calibre normales. El tronco de la arteria pulmonar mide 25 mm. y la aorta ascendente mide 36 mm. No se observan linfonodos mediastínicos aumentados de tamaño. Linfonodo calcificado en ventana aortopulmonar. Esqueleto torácico sin lesiones. Lesión hipodensa de 37 mm en el bazo En el tercio superior del riñón izquierdo se identifican dos lesiones hipodensas, excéntricas, la mayor de 39 mm, la menor presenta una pequeña calcificación periférica.

IMPRESIÓN:
Mediante este examen no contrastado no es posible confirmar o descartar TEP Cambios cicatriciales en el LSI. Lesiones quísticas esplénica y renales. Extensa ateromatosis aórtica y coronaria.